Hallazgos:
Árbol traqueo-bronquial principal permeable. Pulmones adecuadamente insuflados, sin imágenes de condensación ni nódulos mayores de 6 mm. Pequeño nódulo subpleural de 4 mm en segmento superior del LID, con aspecto de linfonodo. Superficies pleurales y pericardio sin alteraciones. Corazón de tamaño normal. Grandes vasos mediastínicos de trayecto y calibre normales. No se observa linfonodos mediastínicos aumentados de tamaño. No se observa lesiones óseas destructivas. Pequeñas hernias de Bochdalek bilateral.

Impresión:
Examen sin hallazgos patológicos.